Hallazgos: Examen limitado por artefacto de movimiento respiratorio, mayor hacia las bases. Vía aérea principal permeable. No se observa focos de condensación ni nódulos pulmonares. Cisura accesoria en el lóbulo inferior derecho, como variante anatómica. No se identifica derrame pleural. Grandes vasos mediastínicos permeables y de calibre normal. Corazón de tamaño normal. No se observa derrame pericárdico. Engrosamiento difuso leve concéntrico de la pared del esófago, sin áreas de estenosis ni imágenes de compresión extrínseca. Sin lesiones óseas de carácter agresivo. Deformidad del tercio medio del cuerpo esternal, que puede ser secuelar traumática.
Impresión diagnóstica: Engrosamiento parietal difuso del esófago, que puede ser de origen inflamatorio.